Informe de TC de tórax
Hallazgos: Cáncer de esófago operado, seguimiento, último examen para comparar de enero de 2019. Hallazgos. Vía aérea principal permeable. No se observa condensaciones ni nódulos sospechosos. Leve enfisema pulmonar paraseptal. Bandas parenquimatosas bibasales de aspecto secuelar postratamiento. No se observa derrame pleural. Signos de trombosis venosa crónica yugular interna y braquiocefálica izquierda, con abundante desarrollo de colaterales venosas mediastínicas y en la pared torácica. Restantes vasos dentro de calibre normal. Placas de ateroma hipodensas parietales aórticas. Corazón de tamaño normal. Extensas calcificaciones de coronarias. No se observa derrame pericárdico. Cambios quirúrgicos de ascenso gástrico extrapleural posterior derecho, anastomosis a amplia, no se observa nódulos adyacentes. No se observa adenopatías ni lesiones óseas de carácter agresivo.
Impresión diagnóstica: Sin evidencia de diseminación secundaria. Trombosis venosa crónica profunda yugular interna y braquiocefálica izquierdas. Ateromatosis aortocoronaria. Enfisema pulmonar.